Informe de TC de tórax

Descripción de hallazgos:
Árbol traqueo bronquial principal permeable. No observo foco de condensación parenquimatosa ni nódulos pulmonares. Banda atelectásica en segmento basal posterior del lóbulo inferior izquierdo. Aorta y arteria pulmonar de calibre normal. No observo adenopatías mediastínicas. Corazón de tamaño normal. No hay derrame pleural, ni pericárdico.

Impresión diagnóstica:
Examen sin evidencias de diseminación intratorácica de su enfermedad de base.